Informe de TC de tórax

Descripción de hallazgos:
Árbol traqueo-bronquial principal permeable. Las áreas de relleno alveolar multifocales, se observan de similar número y discreto menor tamaño y densidad. No se observan lesiones cavitadas. Han disminuido los signos de edema intersticial. Persiste leve derrame pleural bilateral. Pericardio sin alteraciones. Corazón aumentado de tamaño. Grandes vasos mediastínicos de trayecto y calibre normales. Ateromatosis aorto-coronaria. Linfonodos paratraqueales, subcarinales y en ambos hilios, estables en tamaño. Esqueleto torácico sin lesiones traumáticas ni infiltrativas evidentes.

Impresión diagnóstica:
Compromiso pulmonar multifocal, de discreta menor magnitud que en estudio previo. Disminución de los signos de edema pulmonar. Leve derrame pleural bilateral, de similar cuantía que en estudio previo. Ateromatosis aorto-coronaria.